TC DE TÓRAX

HALLAZGOS:
Examen técnicamente adecuado, con buena opacificación de la arteria pulmonar y sus ramas. No se observan defectos de llene en el árbol arterial pulmonar compatibles con trombos. Tronco de la arteria pulmonar de 27 mm de diámetro. Reflujo de medio de contrasta a VCI, venas hepáticas y vena ácigos. Cámaras cardiacas con relación VD/VI < 1. Ateromatosis aórtica y de vasos supraaórticos. Grandes vasos mediastínicos sin alteraciones. No se observan linfonodos mediastínicos aumentados de tamaño. Superficies pleurales y pericardio sin alteraciones. Árbol traqueo-bronquial principal permeable. Engrosamiento bronquial de predominio en el lóbulo inferior derecho. Pulmones adecuadamente insuflados, sin imágenes de condensación. Pequeño nódulo de 2,5 mm en la língula inferior (imagen 258). Esqueleto torácico sin lesiones traumáticas. Espondilosis multisegmentaria.

IMPRESIÓN DIAGNÓSTICA:
Examen sin evidencias de tromboembolismo pulmonar actual. Ateromatosis aórtica.